Antecedentes clínicos: Problemas relacionados con el tabaco.
Hallazgos: Árbol traqueo-bronquial principal permeable. Leve engrosamiento difuso de las paredes bronquiales. No se identifican focos de condensación ni nódulos sospechosos. Superficies pleurales y pericárdicas sin alteraciones. En espiración se observa atrapamiento aéreo en varios lobulillos en lóbulos inferiores Corazón de tamaño normal. Grandes vasos mediastínicos sin alteraciones. No se identifica adenopatías mediastínicas ni hiliares. Disminución difusa de la densidad del hígado. Calcificaciones esplénicas.
Impresión: Signos sugerentes de enfermedad de la vía aérea caracterizada por discreto engrosamiento parietal y atrapamiento aéreo lobulillar. Esteatosis hepática difusa.